TC de tórax
Hallazgos: Arbol tráqueo bronquial principal permeable. Pulmones adecuadamente insuflados. En ambos campos pulmonares se observan numerosas imágenes nodulares, algunas de ellas ramificadas, relacionadas con los vasos pulmonares, que miden hasta 7 mm. Se observan además algunos focos de ocupación del espacio aéreo peribronquial. Corazón de tamaño normal. Grandes vasos mediastínicos de trayecto y calibre normal. Pleura y pericardio sin alteraciones. Se observa una adenopatía hiliar izquierda que mide 10 mm de diámetro. Adenopatías cervicales inferiores levemente aumentadas de tamaño. Múltiples imágenes osteolíticas y otras escleróticas, de aspecto agresivo, en varias costillas, clavículas, vértebras y esternon, la mayor de ellas en la quinta costilla izquierda, como una gran masa que se extiende desde el arco posterior al anterior, con destrucción ósea, reacción perióstica y aumento de partes blandas. IMPRESÓN TOMOGRÁFICA: Imágenes nodulares pulmonares bilaterales, con aspecto de implantes secundarios. Múltiples lesiones óseas metastasicas.